TOMOGRAFÍA COMPUTADA DE TÓRAX

HALLAZGOS:
Árbol tráqueo-bronquial principal permeable. Grandes vasos mediastínicos de trayecto y calibre normal, con placas de ateroma calcificadas en aorta. Pulmones adecuadamente insuflados, con imágenes de condensaciones irregulares y bilaterales, de predominio basal y periférico que han disminuido en relación a examen previo. Se ha hecho evidentes densidades reticulares, asociado a bronquiectasias y bronquiolectasias por tracción, lo que es indicativo de fibrosis. No se observa patrón en panal. Nódulo subpleural de 4,6 mm en el LSD. Múltiples nódulos pulmonares bilaterales menores 4 mm. No se observa derrame pleural ni neumotórax. Linfonodos mediastínicos menores de 10 mm.. Corazón de tamaño normal.

IMPRESIÓN:
Enfermedad pulmonar difusa con disminución de las condensaciones y aparición de signos de fibrosis. Nódulos pulmonares bilaterales de aspecto inespecífico. Ateromatosis aórtica.